TC de tórax
Hallazgos: Se logra adecuado contraste en la arteria pulmonar y sus ramas las cuales no muestran defectos de llene endoluminal sugerente de trombo. La arteria pulmonar mide 23 mm. Aorta de calibre normal, sin hematoma intramural ni flap de disección. Corazón de tamaño normal. Vía aérea central principal permeable. No se observan focos de condensación. Nódulo sólido de 3 mm en el segmento superior del LID (imagen 146). Otro nódulo sólido de 3 mm en el segmento basal anteromedial del LII (imagen 142). Densidades en vidrio esmerilado y reticulo periférico bibasales, mayor a derecha. Superficies pleural y pericárdica sin alteraciones. Linfonodos aumentado de tamaño hiliares derechos, mide hasta 12 mm en su eje menor. No se observan otras adenopatías mediastínicas. Esqueleto óseo sin lesiones destructivas.
Impresión: Examen sin evidencias de tromboembolismo pulmonar ni signos de síndrome aórtico agudo. Discretas opacidades pulmonares periféricas bibasales, inespecíficas. Adenopatías hiliares derechas. Pequeños nódulos sólidos de naturaleza indeterminada.